Tomografía computada de tórax

Descripción de hallazgos:
Árbol tráqueo-bronquial principal permeable. Pulmones bien insuflados, sin imágenes de condensación ni nódulos mayores de 4 mm. No se observa derrame pleural. No se observa linfonodos mediastínicos aumentados de tamaño. Presencia de tejido tímico en mediastino anterior, posiblemente por hiperplasia. Grandes vasos mediastínicos de trayecto y calibre normal. Corazón de tamaño normal. Pericardio sin lesiones. Esqueleto torácico sin lesiones infiltrativas.

Impresión diagnóstica:
Examen sin evidencias de diseminación secundaria.